Informe de TC de tórax

Hallazgos:
Venas axilares y subclavias de calibre conservado, permeables. Leve disminución de calibre de la vena yugulares internas en el tercio distal. Tronco venoso braquiocefálico izquierdo con leve menor calibre que lo habitual en la región distal.. El tronco venoso braquiocefálico derecho disminuido levemente de calibre en un diámetro de 7 x 10 mm en la región distal. Disminución de calibre de la vena cava superior con diámetro mínimo de 10 x 6 mm. No se observan imágenes de trombos en su interior. Vena cava inferior normal. Corazón normal. Arteria pulmonar de calibre conservado. Defectos de llene en arterias segmentarias del lóbulo inferior derecho y basal anteromedial izquierdo. Aorta torácica de trayecto y calibre conservado. Linfonodos mediastínicos e hiliares de tamaño normal. Pequeña hernia hiatal por deslizamiento. Tráquea y bronquios permeables de calibres normales. Parénquima sin focos de condensación ni nódulos mayores de 5 mm. Pleura normal. Cambios degenerativos de columna. Pared torácica sin hallazgos.

Impresión:
Hallazgos compatibles con tromboembolismo pulmonar sin signos de sobrecarga derecha. Disminución de calibre de la vena cava superior y troncos venosos braquiocefálicos.